TC de tórax
Hallazgos: Artefacto de movimiento y estudio en espiración, lo que limita la evaluación. Árbol traqueo-bronquial principal permeable. Traqueostomizado. Escasas secreciones en bronquios principales. Vidrio esmerilado difuso, que compromete todos los lóbulos pulmonares en forma bilateral. Quistes subpleurales periféricos, con panalización de predominio bibasal, asociado a bronquiectasias y bronquiolectasias por tracción. Enfisema pulmonar centrilobular moderado y paraseptal substancial. Superficies pleurales y pericardio sin alteraciones. Corazón de tamaño normal. Calcificaciones coronarias y del plano valvular aórtico. Grandes vasos mediastínicos de trayecto y calibre normales. Ateromatosis calcificada aórtica y de vasos supraaórticos. No se observan linfonodos mediastínicos aumentados de tamaño. Esqueleto torácico sin lesiones de aspecto agresivo. Marcados cambios degenerativos en la columna cervical y dorsal baja - lumbar, con aplastamiento de los cuerpos vertebrales C5-C6. Esteatosis hepática. Divertículos de colon ascendente y descendente, no complicados. Leve dilatación de algunas asas de yeyuno de hasta 29 mm.
Impresión: Vidrio esmerilado difuso, hallazgo indeterminado para neumonía COVID 19. Enfisema pulmonar y signos de fibrosis. Ateromatosis aortocoronaria y de vasos supraaórticos. Esteatosis hepática. Divertículos de colon no complicados.